TC DE TÓRAX

HALLAZGOS:
Arbol traqueo-bronquial principal permeable. No se observa imágenes de condensación. Finas opacidades reticulares bilaterales, de predominio periferico, asociado a opacidades en vidrio esmerilado, bronquioectasias y bronquiolectasias por tracción. Escasa panalización subpleural y peribroncovasculares y leve enfisema de predominio en lóbulos superiores, con respecto a estudio previo no observo cambios significativos. Finas atelectasias subsegmentarias basales derechas. Nódulos pulmonares del lóbulo inferior derecho de 6 y 8 mm (imagen de 62,68) y nódulos subpleurales en lóbulo superior e inferior izquierdos (imagen 95, 84), estos últimos con características de linfonodos típicos. Los nódulos descritos no han variado y no se observa nuevo nódulos. No se observa derrame pleural. Corazón de tamaño normal. No se observa derrame pericárdico. Grandes vasos mediastínicos de trayecto y calibre conservados. Ateromatosis cálcica aórtica. Linfonodos mediastínicos paraaórtico, prevascular y paratraqueal inferior derecho aumentado de tamaño de hasta 9 mm, sin cambios. Esqueleto torácico sin lesiones traumáticas ni infiltrativas. Pequeña hernia hiatal por deslizamiento.

IMPRESIÓN DIAGNÓSTICA:
Enfermedad pulmonar difusa fibrosa, asociada a leve enfisema, que no muestran cambios morfológicos significativos al comparar con estudio previo. Ateromatosis aórtica. Nódulos pulmonares, que permanecen estables.